Hallazgos:
Examen técnicamente adecuado, con buena opacificación de la arteria pulmonar y sus ramas. No se observan defectos de llene en el árbol arterial pulmonar compatibles con trombos. Tronco de la arteria pulmonar de 28 mm de diámetro. Cámaras cardiacas de tamaño conservado, con relación VD/VI < 1. Grandes vasos mediastínicos sin alteraciones. Adenopatías mediastinicas múlticompartimentales, algunas de ellas parcialmente confluentes, a modo de ejemplo de hasta 11 mm a nivel paratraqueal inferior derecha, subcarinales de hasta 19 mm, e hiliares bilaterales de hasta 12 mm. No se observa derrame pleural ni pericardico. Árbol traqueo-bronquial principal permeable. En ambos campo pulmonares se observan opacidades en vidrio esmerilado, redondeadas, multifocales, de distribución predominantemente periférica, algunas de ellas asociado a engrosamiento de los septos interlobulillares, configurando aspecto de ¨empedrado¨, mayor hacia los segmentos basales. No se observa imágenes de condensación. No se observa nódulos de aspecto sospechosos. Esqueleto torácico sin lesiones. En las imágenes del hemiabdomen superior visible de identifica disminución difusa de la densidad hepática, compatible con infiltración grasa. Vía biliar fina.

Impresión diagnóstica:
Examen sin evidencias de tromboembolismo pulmonar. Signos de neumonía multifocal bilateral, con patrón imagenologico típicamente reportado para COVID 19 (RSNA 2020). Adenopatías mediastinicas e hiliares, de aspecto reactivo. Moderada esteatosis hepática difusa.